DESCRIPCIÓN DE HALLAZGOS: Árbol tráqueo-bronquial principal permeable. Campos pulmonares sin imágenes de condensación. Atelectasias subsegmentarias bibasales. Opacidades reticulares subpleurales bibasales que disminuyen en posición prono, posiblemente en contexto de hipoventilación. Grandes vasos mediastínicos de trayecto y calibre normal. Ateromatosis cálcica del arco aórtico. No se observa linfonodos mediastínicos aumentados de tamaño. No se observa derrame pleural. Corazón de tamaño normal. Espondilosis dorsal. No se identifican lesiones destructivas en el esqueleto óseo torácico.
IMPRESIÓN: Leve ateromatosis cálcica aórtica.